TC DE TÓRAX

DESCRIPCIÓN DE HALLAZGOS:
Examen técnicamente limitado por artefacto de movimiento. En estas condiciones, la tráquea y bronquios principales impresionan permeables en sus segmentos evaluables. Pulmones hipoinsuflados con múltiples áreas de vidrio esmerilado, algunas de ellas impresionan corresponder a retículo intralobulillar. Bronquiolectasias por tracción de predominio en ambas bases. Áreas de relleno alveolar en segmento lingular inferior. Placas pleurales calcificadas derechas. No se observa derrame pleural. Pericardio sin alteraciones. Corazón aumentado de tamaño. Aorta elongada con ateromatosis calcificada, que se extiende a troncos supraaorticos y arterias coronarias. Restantes grandes vasos mediastínicos de trayecto y calibre normales. No se observan linfonodos mediastínicos aumentados de tamaño. Cambios degenerativos de columna dorsal. Hernia diafragmática posterior derecha, con contenido adiposo.

IMPRESIÓN:
Enfermedad pulmonar difusa, con algunos elementos de fibrosis, con patrón posible UIP. Áreas de condensación en segmento lingular inferior. Enfermedad pleural por asbesto. Cardiomegalia. Ateromatosis aorto-coronaria.